INFORME DE TC DE TÓRAX

HALLAZGOS:
Pulmones hipoinsuflados. Árbol traqueo bronquial principal permeable. No se observan imágenes de condensación. Formación quística de 18 mm de diámetro en el segmento basal posterior del lóbulo inferior derecho. Persiste nódulo de 4 mm adyacente a la pleura en el segmento basal lateral del lóbulo inferior izquierdo de similares características. No se observan otros nódulos. Opacidad en vidrio esmerilado en el segmento apicoposterior del lóbulo superior izquierdo que podría corresponder a un foco inflamatorio.infeccioso. Leve derrame pleural izquierdo. Persisten linfonodos mediastínicos menores de 10 mm en ubicación pretraqueal, subcarinal, prevasculares y paracardíacos. Corazón de tamaño normal. Leve derrame pericárdico. Aorta torácica y grandes vasos mediastínicos de trayecto conservado. Calcificaciones parietales aórticas y en arterias coronarias. Esófago dilatado. Hernia hiatal por deslizamiento.

IMPRESIÓN:
Nódulo pulmonar del lóbulo inferior izquierdo de naturaleza indeterminada, sin cambios. Leve derrame pleural izquierdo y leve derrame pericárdico. El foco en vidrio esmerilado del LSI puede corresponder a un foco inflamatorio-infeccioso Ateromatosis cálcica aórtica y coronaria. Hernia hiatal.